TC de tórax
Hallazgos: Adquisición en espiración, lo que limita la calidad del estudio. Tubo endotraqueal con extremo distal a 36 mm de la carina. Consolidación del lóbulo inferior izquierdo, que presenta realce algo heterogéneo. Algunas imágenes de ocupación bronquial en lóbulo inferior izquierdo. Banda atelectásica del lóbulo inferior derecho y opacidades en vidrio esmerilado posteriores derechas, posiblemente hipoventilatorias. No se observa derrame pleural. Corazón de tamaño normal. No se observa derrame pericárdico. Grandes vasos mediastínicos de calibre y trayecto normal. Mamaria interna izquierda de trayecto tortuoso. Vía venosa central en yugular derecha con extremo distal en vena cava superior. No se observan linfonodos aumentados de tamaño. Esqueleto torácico sin lesiones traumáticas ni destructivas. Sonda de alimentación con extremo distal en antro gástrico.
Impresión: Consolidación del lóbulo inferior izquierdo con imágenes de ocupación de algunos bronquios segmentarios, dado antecedentes considerar dentro de las posibilidades un origen inflamatorio infeccioso.